INFORME DE TC DE TÓRAX

DESCRIPCIÓN DE HALLAZGOS:
Tráquea y bronquios principales permeables, de calibre conservado. Bronquiectasias por tracción y quistes en panal de abeja, con mínimo retículo, todos estos hallazgos de distribución periférica Y de predominio basal. Múltiples áreas en vidrio esmerilado de distribución parcheada bilaterales, periféricos y peribroncovasculares, con predominio en el lóbulo superior izquierdo. Leve engrosamiento liso de los septos interlobulillares. Derrame pleural bilateral, moderado a derecha y leve a izquierda. Cardiomegalia. Sin derrame pericárdico. Ateromatosis calcificada de vasos coronarios. Tronco de la arteria pulmonar dilatado, mide 32 mm. Aorta de trayecto normal, presenta aumento de su calibre difusa desde el arco distal hacia caudal. El lumen de la aorta y irregular secundario a ateromatosis no calcificada, que se extienden al origen de los troncos supraaórticos, con mayor compromiso de la subclavia izquierda. Leve dilatación de arterias bronquiales desde la aorta hacia descendente proximal hasta 2,8 mm. No se observa linfonodos mayores de 10 mm. Esqueleto torácico sin lesiones óseas destructivas. Cambios degenerativos de columna vertebral dorsal.

IMPRESIÓN:
Enfermedad pulmonar difusa con patrón de UIP. Las áreas en vidrio esmerilado parcheadas bilaterales sugieren infección o exacerbación. Algunos signos de edema pulmonar. Cardiomegalia. Ateromatosis severa aortocoronaria, con dilatación aórtica y placas de aspecto vulnerable aórticas y en arteria subclavia izquierda. Dilatación de la arteria pulmonar. Derrame pleural bilateral mayor derecha.